TC de tórax

Hallazgos:
Artefacto de movimiento respiratorio. Vía aérea principal permeable. Atelectasia parcial de lóbulos inferiores. No se observa imágenes de condensación. No se identifica nódulos sospechosos. Pequeños nódulos calcificados bilaterales, benignos. Leve derrame pleural derecho y laminar a izquierda. Corazón de tamaño normal. No se aprecia derrame pericárdico. Leve dilatación del tronco de la arteria pulmonar de hasta 31 mm. Resto de grandes vasos mediastínicos permeables, de calibre normal. Ateromatosis aórtica. Como variante anatómica se identifica vena cava superior izquierda persistente, la cual drena al seno coronario. No se observa vena innominada. No se observa linfonodos mediastínicos aumentados de tamaño. No se identifica lesiones óseas traumáticas ni destructivas. Catéter venoso yugular derecho con extremo distal en vena cava superior. Tiroides aumentada de tamaño, con nódulos bilaterales de hasta 6 mm.

Impresión diagnóstica:
Derrame pleural leve a derecha y laminar a izquierda. Leve dilatación del tronco de la arteria pulmonar. Bocio nodular. Vena cava superior izquierda persistente.